Tomografía computada de tórax
Descripción de hallazgos: Tráquea y bronquios principales permeables, engrosamiento difuso de las paredes bronquiales de aspecto inflamatorio más evidente en lóbulos inferiores. Opacidades alargadas, parcialmente calcificadas en lóbulos inferiores con respecto de broncoceles. En el lóbulo superior izquierdo se ve una masa ovalada marcadamente retráctil, que determina oclusión del bronquio del segmento apical posterior, mide aproximadamente 4 cm, y presenta calcificación parcial. Foco de opacidades en árbol en brote agrupadas en segmento superior del lóbulo inferior izquierdo. El lóbulo inferior izquierdo se observa un una opacidad nodular de aproximadamente 9 mm (imagen 197). Imágenes de impactación mucosa bronquial en segmentarios de ambos lóbulos inferiores. Moderado enfisema pulmonar. Corazón y vasos mediastínicos de calibre conservado, calcificación severa de la aorta torácica y calcificación leve de arterias coronarias. No se identifica derrames pleural ni pericárdico.
Impresión diagnóstica: Masa retráctil parcialmente calcificada del lóbulo inferior izquierdo, plantea diagnóstico diferencial entre una lesión neoplásica versus atelectasia redonda. Moderado enfisema pulmonar. Foco de bronquiolitis en lóbulo inferior izquierdo. Opacidad nodular del lóbulo inferior izquierdo de naturaleza incierta. Adenopatías mediastínicas. Ateromatosis aortocoronaria.